Tomografía computada de tórax
Hallazgos: Árbol traqueo bronquial principal permeable. No se observan focos de condensación. No han aparecido nódulos de aspecto sospechoso. Nódulos descritas en estudios previos, en segmento apical (Imagen 75) y posterior de lóbulo superior derecho (imagen 106), segmento anterior del lóbulo superior derecho (imagen 121) y en língula (imagen 204), no presentan cambios significativos. Superficies pleurales y pericardio sin lesiones. Corazón de tamaño normal. Calcificaciones coronarias. Grandes vasos mediastínicos de trayecto y calibre normales. No se observa adenopatías mediastínicas, hiliares ni axilares. Reservorio de quimioterapia en espesor del tejido celular subcutáneo de la región pectoral derecha con extremo de catéter en vena cava superior. Focos escleróticos inespecíficos en el aspecto lateral del quinto arco costal izquierdo, sin cambios. Fracturas costales antiguas bilaterales. Fractura con leve acuñamiento anterior del cuerpo vertebral de T7. No se observa lesiones óseas infiltrativas.
Impresión: Pequeños nódulos pulmonares bilaterales sin cambios. Fractura por acuñamiento de T7.